Tomografía computada de tórax
Hallazgos: Tráquea y bronquios principales de calibre conservado y permeable. Arco aórtico y vasos supraaórticos de calibre conservado. Corazón de tamaño normal. No se observa derrame pericárdico. No se observa adenopatías mediastínicas. Parénquima pulmonar de adecuada transparencia. Nódulo de 3 mm calcificado en el segmento posterior del lóbulo superior derecho. Nódulo de 4 mm en el lobulo inferior izquierdo, adosado a la superficie pleural. No se observa masas ni condensaciones. No se observa derrame pleural ni neumotórax. IMPRESIÒB TOMOGRÀFICA Nodulos pulmonares de aspecto benigno, uno calcificado y el otro adosado a la superficie pleural (posiblemente linfonodo intrapulmonar). Sin evidencias de fibrosis.